Hallazgos:
Adecuada opacificación del tronco y las ramas de arteria pulmonar. El tronco de arteria pulmonar mide 29 mm en la aorta ascendente 30 mm. Defecto no oclusivo en rama anterior del lóbulo superior izquierdo. No observo ramas pulmonares ocluida ni estenóticas. Corazón de tamaño normal, sin dilatación de VD. Tráquea y grandes bronquios permeables. Cicatrices lineales levemente retractiles en lóbulos inferiores, y segmento posterior del lóbulo superior derecho este último nivel asociada a dilataciones bronquiales. Fenómenos hipoventilatorio basales, atenuación pulmonar no homogénea "en mosaico". No hay derrame pleural ni pericárdico. No observo adenopatías mediastínicas. Pequeña hernia hiatal.

Impresión:
Secuelas de tromboembolismo en rama segmentaria del lóbulo superior izquierdo. Algunos signos de tromboembolismo pulmonar crónico, sin imagen de material central en las arterias pulmonares. Pequeña hernia hiatal.